TC de tórax
Descripción de hallazgos: Traquea permeable. Masa sólida en la región central del lóbulo superior derecho, con amputación de las estructuras broncovasculares para dicho lóbulo, que se extiende al mediastino medio, cruzando la línea media, que determina atelectasia del parénquima distal, impresiona de infiltrar la pared de la tráquea distal y del bronquio fuente derecho, contacta la aorta ascendente con un fino plano de clivaje adiposo con esta estructura vascular y mide aproximadamente 9,8 x 6,9 cm en su mayores dimensiones en el plano axial. Dicha masa determina significativa disminución de calibre de la vena cava superior, con paso filiforme del medio contraste hacia la aurícula derecha y desarrollo de algunos vasos colaterales en la región escapular derecha. Moderado derrame pleural derecho. No se observa nódulos pleurales. Derrame pleural laminar izquierdo. Enfisema paraseptal y centrolobulillar y leve. Algunos nódulos pulmonares izquierdos de hasta 8 mm. Aorta torácica permeable, con placas de ateroma mixtas parietales aórticas. Origen aberrante de arteria subclavia derecha como variante anatómica. Dilatación sacular del arco aórtico. Cámaras cardíacas de tamaño normal. Calcificaciones coronarias. Adenopatías cervicales inferiores y mediastínicas prevasculares, paraaórticas, paratraqueales superiores e inferiores derechas, subaórticas, subcarinales e hiliares bilaterales de hasta 19 mm en el eje menor. Las adenopatías cervicales derechas determinan desviación de la tráquea hacia contralateral. Aumento de la densidad del tejido adiposo subcutáneo de la región escapular y pectoral derecha, con engrosamiento del plano cutáneo, compatibles con edema. Fractura en hueso patológico del tercer arco costal anterior derecho y pequeña fractura no desplazada del cuarto arco costal anterior derecho. Fractura de cuarto y sexto arcos costales anteriores izquierdos. Aplastamiento de cuerpo vertebral dorsal T9.
Impresión: Masa pulmonar central en el lóbulo superior derecho con extensión al mediastino de aspecto neoplásico asociada severa compresión de vena cava superior, adenopatías cervicales inferiores, mediastínicas e hiliares bilaterales y derrame pleural bilateral. Nódulos pulmonares izquierdos que puede corresponder a implantes secundarios. Enfisema pulmonar. Ateromatosis aortocoronaria. Fracturas costales bilaterales, la del tercer arco costal anterior derecho, impresiona en hueso patológico.